Descripción de hallazgos:
Vía aérea principal permeable. Bronquiectasias cilíndricas en el segmento lateral del lóbulo medio, con algunas impactaciones mucosas. Bronquiectasias y bronquiolectasias por tracción bilaterales, con gradiente ápico basal, asociado a áreas de retículo bilateral de distribución periférica, con algunos focos de panalización en el lóbulo medio y lóbulo inferior derecho, de similar cuantía y distribución que estudio previo. No se observa focos de condensación. Nódulos pulmonares en el segmento basal lateral del LID, mide 10 mm (imagen 205), en el segmento basal posterior del LID, mide 5 mm (imagen 231), sin variaciones. Otros nódulos de hasta 4 mm en el lóbulo superior derecho, también estables. No se identifica nuevos nódulos. Corazón de tamaño normal. Calcificaciones parietales coronarias. Grandes vasos mediastínicos de calibre y trayecto normal. El tronco de la arteria pulmonar mide 27 mm. Adenopatías mediastínicas paratraqueal inferior derecha y paraaórtica, de 10 mm, sin cambios. Resto de linfonodos mediastínicos de tamaño normal. Esqueleto torácico sin lesiones traumáticas ni infiltrativas.

Impresión diagnóstica:
Enfermedad pulmonar difusa con fibrosis, con patrón compatible con UIP, sin cambios significativos respecto a estudio previo. Nódulos pulmonares de naturaleza indeterminada y adenopatías mediastínicas, también sin cambios. Ateromatosis coronaria.